TC de tórax
Hallazgos: Vía aérea principal permeable. Tubo traqueal a 34 mm de la carina. Focos de condensación y vidrio esmerilado bilaterales de distribución parcheada, peribroncovasculares y periféricos, de predominio en los lóbulos inferiores. Discreto engrosamiento septal en algunas áreas de vidrio esmerilado, constituyendo un patrón "en empedrado". No se observa derrame pleural. Grandes vasos mediastínicos de calibre conservado. Corazón de tamaño normal. Leve cantidad de líquido pericárdico. Linfonodos mediastínicos menores de 10 mm. Linfonodos hiliares derechos de hasta 11 mm. Catéter central derecho con extremo distal en vena cava superior. Sonda enteral avanzada a estómago. Esqueleto torácico sin lesiones destructivas. Moderada dilatación de la vía biliar extrahepática. Clips quirúrgicos de colecistectomía.
Impresión: Neumonía multifocal. Adenopatías hiliares derechas.